Informe de TC de tórax

Antecedentes clínicos:
Examen solicitado para TAVI.

Descripción de hallazgos:
Engrosamiento y calcificaciones en la válvula aórtica con limitación de su apertura. Calcio valvular de 1457 UA Placas de ateroma en la pared aórtica y arterias ilíacas, algunas gruesas y de morfología irregular. Estenosis de arterias ilíacas, mayor en el lado derecho. Troncos supraaórticos y arterias abdominales permeables. Las medidas de la aorta son las siguientes: Anillo valvular: 24 x 18 mm (perímetro: 66 mm; área: 324 mm²). Región sinusal: 30 mm (diámetro máximo). Unión sinotubular: 25 mm. Aorta ascendente: 35 mm. Cayado: 26 mm. Descendente. 20 mm. Suprarrenal: 13 mm. Infrarrenal: 9 mm. Ilíaca derecha 5 mm. Ilíaca izquierda: 5,5 mm. Subclavia derecha: 5,6 mm. Subclavia izquierda: 4,3 mm. La distancia desde el anillo valvular al nacimiento de la CD es de 8 mm y a la coronaria izquierda de 10 mm. Calcificaciones en arterias coronarias. Engrosamiento del VI en el septo. Gruesas calcificaciones en el anillo de la válvula mitral. Tronco la arteria pulmonar de calibre conservado. Parénquima pulmonar normal. No se observa derrame pleural. Hígado de tamaño normal. Lesión focal hepática en el lóbulo derecho de 24 mm. Vía biliar de calibre normal. Páncreas, bazo y glándulas suprarrenales normales. Riñones bien situados, sin lesiones focales. Vejiga distendida parcialmente, sin imágenes patológicas. En el tubo digestivo no se observan engrosamientos parietales o dilatación. Diverticulosis de colon. Barras de estabilización de columna lumbar.

Impresión diagnóstica:
Estenosis aórtica. Hipertrofia ventricular izquierda asimétrica. Aterosclerosis aórtica e iliaca. Estenosis de arterias ilíacas, mayor a derecha. Lesión focal hepática no evaluable con este examen. Diverticulosis de colon.